Tomografía computada de tórax
Hallazgos: Control prótesis aórtica: Endoprótesis aórtica de 40 x 35 mm que se extiende desde el nivel del nacimiento de la arteria subclavia izquierda hasta el hiato aórtico. En la aorta descendente la prótesis presenta un trombo luminal excéntrico hacia posterior que disminuye el calibre vascular, mayor en la región inferior, con un diámetro de 33 x 19 mm a este nivel. Inmediatamente a distal, en el componente del tercio inferior, se observa una invaginación de la pared de la endoprótesis hacia la región anterior del lumen que determina una división del lumen aórtico en 2, con permeabilidad y sin trombosis. La aorta abdominal post-protésica visible está permeable y sin trombos. No se observan signos de endofuga. Troncos supraaórticos permeables. El origen de la subclavia izquierda obliterado, sin embargo distal a este punto está permeable. Arteria pulmonar de calibre normal. Corazón de tamaño normal. Vía aérea permeable. No se observan focos de condensación. Bandas atelectásicas bilaterales basales. Mínima cantidad líquido pleural bilateral. Estructura ósea sin lesiones.
Impresión diagnóstica: Trombosis periférica en el lumen de la endoprótesis aórtica, mayor en la aorta descendente distal. Invaginación del componente distal de la endoprótesis aórtica. Atelectasias basales y mínimo derrame pleural bilateral.